TC DE TÓRAX
ANTECEDENTES: Obs tromboembolismo pulmonar.
HALLAZGOS: Regular opacificación del territorio vascular pulmonar. En éstas condiciones no se observan defectos de llene que sugieran trombos. El tronco de la arteria pulmonar de calibre conservado, mide 28 mm. Aorta torácica de trayecto y calibre conservado. Corazón de tamaño normal. Leve cantidad de líquido pericárdico. Linfonodos mediastínicos levemente aumentados de tamaño. Tráquea y bronquios permeables. Focos de condensación y vidrio esmerilado peribronquial y periféricos bilaterales, de predominio basal, en algunas zonas con patrón en perilobulillar. No se observan nódulos sospechosos. No se observa derrame pleural. Estructura ósea sin lesiones destructivas o infiltrativas.
IMPRESIÓN: Examen sin hallazgos sugerentes de tromboembolismo pulmonar. Focos de condensación y vidrio esmerilado de predominio basal bilateral que plantea el diagnóstico de neumonía organizada.